Informe de TC de tórax

Hallazgos:
Tráquea y grandes bronquios permeables, de calibre normal. Pulmones insuflados, Nódulo de 4 mm en lóbulo inferior izquierdo (imagen 184). El esófago torácico distendido con contenido líquido, de paredes finas. Grandes vasos mediastínicos de calibre y trayecto normal, corazón de tamaño conservado. No observo alteraciones de la pleura, ni pericardio. No se demostró adenopatías hiliares, ni mediastínicas.

Impresión:
Nódulo pulmonar de naturaleza indeterminada.